Tomografía computada de tórax
Hallazgos: Tubo de traqueostomía bien situado. Tráquea y bronquios principales permeables, con leve engrosamiento difuso de las paredes. Parénquima pulmonar sin focos de condensación. Atelectasia parcial de los segmentos basales del lóbulo inferior izquierdo secundaria a parálisis frénica, caracterizada por adelgazamiento y ascenso diafragmático. Atelectasia parcial del lóbulo medio. Pequeño nódulo de 2 mm en el segmento apicoposterior de lóbulo superior izquierdo (imagen 103), sin cambios. Otros pequeños nódulos calcificados benignos. No se observa nódulos mayores de 4 mm. Pleuras y pericardio sin alteraciones. Corazón de tamaño conservado. Grandes vasos mediastínicos de trayecto normal. Dilatación de la aorta ascendente, que alcanza los 43 mm. Placas de ateroma parcialmente calcificadas en aorta y ramas supraaórticas. Marcapasos en hemitórax superior izquierdo con electrodos en ventrículo derecho y orejuela derecha.
Impresión diagnóstica: Pequeño nódulo pulmonar del lóbulo superior izquierdo, sin cambios. Signos de parálisis frénica izquierda. Dilatación de aorta ascendente. Ateromatosis aórtica.